Informe de TC de tórax

Antecedentes clínicos:
Enfermedad pulmonar difusa. Se cuenta con examen de 2014.

Hallazgos:
Vía aérea principal permeable. No se observa focos de condensación. Extensas bronquiectasias y bronquiolectasias por tracción de predominio basal, asociadas a algunos focos de panalización, opacidades reticulares y en vidrio esmerilado pulmonares bilaterales. Lóbulos inferiores están disminuidos de volumen y su compromiso fibrótico es homogéneo, además destaca la acentuada fibrosis de las regiones anteriores de los lóbulos superiores y la neta interfase entre las zonas de fibrosis y el pulmón sano. Nódulo pulmonar sólido de 9 mm en segmento basal posterior del lóbulo inferior izquierdo (imagen 200). Leve engrosamiento parietal de un espacio quístico del mismo segmento (imagen 173). No se observa derrame pleural. Leve dilatación del tronco arterial pulmonar, mide 31 mm. Escasas calcificaciones parietales aórticas y en el origen de los troncos supraaórticos. Corazón de tamaño normal. No se observa derrame pericárdico. Calcificaciones en arterias coronarias. Linfonodos mediastínicos, subaórticos y paratraqueales inferiores bilaterales aumentados de tamaño hasta 15 mm. No se observa lesiones óseas destructivas.

Impresión diagnóstica:
Enfermedad pulmonar difusa fibrosante extensa, cuyo patrón puede corresponder a UIP o a NSIP fibrosa. La distribución del compromiso plantea la posibilidad de que corresponda a una fibrosis secundaria (no idiopática). Dilatación del tronco de la arteria pulmonar. Adenopatías mediastínicas. Nódulo pulmonar del lóbulo inferior izquierdo, de naturaleza indeterminada. Ateromatosis aortocoronaria.